Informe de TC de tórax

Hallazgos:
Se logra adecuada opacificación de la arteria pulmonar y ramas segmentarias. No se observan defectos de llene luminales sugerentes de trombo. Arteria pulmonar de calibre normal (25 mm) a nivel de la bifurcación. Cámaras cardiacas de tamaño normal, sin desviación septal y con relación VD/VI menor a 1. No se observa derrame pericardico. Árbol tráqueo-bronquial principal permeable. Grandes vasos mediastínicos de calibre normal. Pulmones adecuadamente insuflados. Opacidades reticulares y signos de atrapamiento aéreo con áreas de panalización, bronquiectasias y bronquiolectasias por tracción, de predominio en lóbulos superiores. En el aspecto más caudal del lóbulo medio se observa focos de relleno alveolar asociado a aumento de la atenuacion en vidrio esmerilado. No se observa derrame pleural ni neumotórax. No se observa linfonodos mediastínicos aumentados de tamaño. Lesión hipodensa lobulada de 23 x 16 mm, en la porción inferior del lóbulo tiroídeo derecho.

Impresión diagnóstica:
Examen sin evidencia de tromboembolismo pulmonar. Enfermedad pulmonar difusa con abundante fibrosis sugerente de neumonitis por hipersensibilidad. Probables focos neumónicos del lóbulo medio Nódulo hipodenso tiroideo derecho. Se sugiere caracterizar con ecografía.